Informe de TC de tórax

Hallazgos:
Examen técnicamente adecuado, con buena opacificación de la arteria pulmonar y sus ramas. Se identifican múltiples defectos de llene centrales y dilatación de las ramas segmentarias medial y lateral del lóbulo medio y basal anterior del lóbulo inferior derecho, y en las ramas para los segmentos basal posterior, basal lateral y basal anteromedial del lóbulo inferior izquierdo compatibles con trombos agudos. Tronco de la arteria pulmonar de 23 mm de diámetro. Cámaras cardiacas de tamaño conservado, con relación VD/VI < 1. Leve ateromatosis del arco aórtico. Resto de los grandes vasos mediastínicos sin alteraciones. No se observan linfonodos mediastínicos aumentados de tamaño. No se identifica derrame pleural ni pericárdico. Árbol traqueo-bronquial principal permeable. Pulmones sin imágenes de condensación ni nódulos pulmonares sospechosos. Nódulo poligonal de 7 mm en segmento anterior del lóbulo superior derecho, con aspecto linfonodo intrapulmonar. Atelectasia parcial del segmento anterior del LSD y atelectasias subsegmentarias en el lóbulo inferior derecho y en el segmento anterior del LSI. Mínima enfisema paraseptal. No se observan linfonodos mediastínicas ni pulmonares hiliares aumentados de tamaño. Esqueleto torácico sin lesiones destructivas ni infiltrativas evidentes.

Impresión diagnóstica:
Tromboembolismo pulmonar segmentario bilateral en las localizaciones descritas, de aspecto agudo y sin signos de sobrecarga de cavidades cardíacas. Mínimo enfisema pulmonar. Atelectasia parcial del segmento anterior del lóbulo superior derecho y atelectasias subsegmentarias en el lóbulo inferior derecho y superior izquierdo. Ateromatosis aórtica.